Descripción de hallazgos:
Aorta torácica de calibre y trayecto conservados en todos sus segmentos. No se observa flap de disección ni dilataciones aneurismáticas. Tronco de la arteria pulmonar de 21 mm de diámetro. Disminución del calibre del tronco de la arteria pulmonar izquierda por masa hiliar, sin identificarse trombos. Normal origen de los vasos supraaórticos. Corazón de tamaño normal. Linfonodos mediastínicos paratraqueales ycervicales inferiores aumentados de tamaño, de hasta 18 mm. Lesión masiforme en la base pulmonar izquierda, parcialmente delimitada, con realce heterogéneo y que determina un efecto de masa caracterizado por amputación del bronquio fuente izquierdo, con atelectasia total del pulmón izquierdo, compresión y desplazamiento del mediastino hacia la derecha. Se asocia a un engrosamiento pleural irregular y derrame pleural ipsilateral, con signos de loculación. En el campo pulmonar derecho no se observan focos de condensación. Atelectasias subsegmentarias en el lóbulo medio y lóbulo inferior derecho No se identifica derrame pericárdico. Esqueleto torácico sin lesiones traumáticas ni infiltrativas evidentes. Incidentalmente se obsevan adenopatías retroperitoneales.

Impresión:
Estudio angiográfico de tórax sin hallazgos de significado patológico. Lesión masiforme en la base pulmonar izquierda, de carácter neoplásico, asociado a un severo derrame pleural derecho, engrosamiento pleural ipsilateral y adenopatías mediastínicas y cervicales